Tomografía computada de tórax
Hallazgos: Árbol tráqueo-bronquial principal permeable. Grandes vasos mediastínicos de trayecto y calibre normal. Múltiples focos de condensación, asociados a áreas en vidrio esmerilado y engrosamiento del intersticio peribroncovascular, con la presencia de algunas bronquiectasias cilindricas a nivel de los lóbulos inferiores. Atelectasia de los segmentos basales de ambos lóbulos inferiores, asociado a la presencia de moderado derrame pleural bilateral. No se observa linfonodos mediastínicos aumentados de tamaño. Corazón de tamaño normal.
Impresión diagnóstica: Los hallazgos descritos pueden estar en el contexto de un síndrome de distress respiratorio del adulto.